TC DE TÓRAX

ANTECEDENTES:
Obs Neoplasia el tubo digestivo. Anemia severa en estudio.

HALLAZGOS:
Tráquea y bronquios permeables, de calibre normal. Opacidades lineales de aspecto atelectásico basal posterior bilateral. No se observan focos de condensación. Focos de aumento atenuación en vidrio esmerilado parcheado en los lóbulos superiores y lóbulo medio, inespecíficos. No se observan nódulos sospechosos. Pequeños quistes enfisematosos no mayores de 10 mm. Superficies pleurales normales, sin derrame. Grandes vasos del mediastino de trayecto y calibre normal. Corazón de tamaño normal. Leve cantidad líquido pericárdico. No se observan linfonodos mediastínicos o hiliares aumentados de tamaño. Nódulo tiroideo derecho calcificado. No se identifican lesiones óseas. Nódulo superficial de pared torácica anterior derecha de 17 mm. que tiene relación con la prolongación medial de la mama.

IMPRESIÓN:
Focos de vidrio esmerilado bilateral inespecífico, posiblemente inflamatorio. Atelectasias basales bilaterales. Nódulo torácico anterior derecho que puede ser de origen mamario.